Tomografía computada de tórax
Hallazgos: Árbol traqueo-bronquial principal permeable. No se observan imágenes de condensación. Pequeños nódulos pulmonares bilaterales de hasta 3 mm, sin cambios significativos respecto a estudio previo (imágenes 18, 156, 187 y 219) Bronquiectasias cilíndricas para los segmentos anteriores de los lóbulos superiores, língula y lóbulo medio. Persiste el tenue patrón en mosaico pulmonar bilateral, con opacidades en vidrio esmerilado parcheadas, sin objetivar atrapamiento en fases espirativas. Superficies pleurales y pericardio sin alteraciones. Corazón de tamaño normal. Grandes vasos mediastínicos de trayecto y calibre normales. Placas ateromatosas calcificadas aortocoronarias y en algunos troncos vasculares supraaórticos. No se observan linfonodos mediastínicos aumentados de tamaño. Tampoco se identifican adenopatías en cadenas mamarias internas ni axilares. Esqueleto torácico sin lesiones traumáticas ni infiltrativas evidentes. Cambios degenerativos en columna dorsal. Engrosamiento del plano cutáneo de la mama derecha, con pequeño aumento de densidad nodular del tejido adiposo subcutáneo, de leve menor tamaño respecto estudio previo, posiblemente post quirúrgico.
Impresión: Pequeños nódulos pulmonares bilaterales, sin cambios. Bronquiectasias cilíndricas bilaterales. Ateromatosis aortocoronaria. Cambios postquirúrgicos en la región mamaria izquierda.